Tomografía computada de tórax

Descripción de hallazgos:
Árbol traqueo-bronquial principal permeable. No se observa imágenes de condensación ni nódulos de aspecto sospechoso. Superficies pleurales y pericárdicas sin alteraciones. Corazón de tamaño normal. Grandes vasos mediastínicos de trayecto y calibre conservados. Aumento de tamaño de la glándula tiroides, a expensas de nódulos de realce heterogéneo en el lóbulo izquierdo, el mayor de ellos se extiende al mediastino superior. Nódulo sólido en el espacio prevascular izquierdo de 17 x 9 mm, con realce similar a la glándula tiroides. No se observa adenopatías hiliares y mediastínicas. Esqueleto torácico sin alteraciones traumáticas ni infiltrativas.

Impresión diagnóstica:
Bocio nodular, con extensión intratorácica. Nódulo mediastínico prevascular izquierdo que puede ser de origen tiroideo.